TC de tórax

Hallazgos:
Examen técnicamente adecuado, con buena opacificación de la arteria pulmonar y sus ramas. No se observan defectos de llene en el árbol arterial pulmonar compatibles con trombos. Tronco de la arteria pulmonar de 26 mm de diámetro. Cámaras cardiacas de tamaño conservado, con relación VD/VI < 1. Dilatación aneurismática de la aorta distal a la emergencia de la subclavia, que mide hasta 38 mm, sin variación significativa. No se observan linfonodos mediastínicos aumentados de tamaño. Superficies pleurales y pericardio sin alteraciones. Árbol traqueo-bronquial principal permeable. Tenues opacicades en vidrio esmerilado que compromente las regiones dependendientes de todos los lóbulos pulmonares con mayor compromiso hacia las bases. Esqueleto torácico con cambios degenerativos.

Impresión diagnóstica:
Examen sin evidencias de tromboembolismo pulmonar. Tenue opacidad en vidrio esmerilado difuso, que puede estar dada por hipoventilacion. Dilatación aneurismática de la aorta torácica.